Informe de TC de tórax

Hallazgos:
Árbol traqueo-bronquial principal permeable. Opacidades centrolobulillares, algunas con disposición en árbol en brote, y otras en vidrio esmerilado bilaterales, con predominio en el LSD, donde confluyen conformando un foco de condensación, asociado a engrosamiento bronquial, de aspecto inflamatorio infeccioso. Superficies pleurales y pericardio sin alteraciones. Corazón de tamaño normal. Grandes vasos mediastínicos de trayecto y diámetro normales. Adenopatías hiliares bilaterales, paratraqueales derechas, subcarinales, paraaorticas y subaaorticas, donde alcanzan los 18 mm Esqueleto torácico sin lesiones traumáticas ni infiltrativas evidentes. En las porciones visibles del abdomen se aprecia el bazo aumentado de tamaño y cálculo en la vesicula biliar.

Impresión diagnóstica:
Signos de bronquiolitis bilateral, asociado a foco de condensación en el LSD, sugerente de cuadro inflamatorio infeccioso multifocal. Adenopatías hiliares y mediastinicas bilaterales. Esplenomegalia. Colelitiasis.